TOMOGRAFÍA COMPUTADA DE TÓRAX
HALLAZGOS: En el lóbulo inferior izquierdo se observa importante engrosamiento intersticial, peribronquial con imagen de ocupación del espacio aéreo que rodea las estructuras broncovasculares en la región central, asociado a septos engrosados y una imagen nodular basal de 2.7cm, hallazgos compatibles con una linfangitis carcinomatosa. No se observan nódulos sospechosos en el resto del parénquima. Escasas imagenes de enfisema pulmonar. Leve derrame pleural bilateral, sin evidente engrosamiento pleural. Grandes vasos del mediastino de trayecto y calibre conservado. Trombo subsegmentario basal derecho y superior izquierdo. Corazón de tamaño normal. La relación VD - VI es menor de 1. Leve derrame pericárdico. Extensas adenopatías mediastínicas, bilaterales, de hasta 24 mm de diámetro. Adenopatías hiilares izquierdas de hasta 15 mm. con 11 de contraste endovenoso su aspecto es heterogéneo. También se observan adenopatías cervicales inferiores bilaterales, la mayor de ellas de 14 mm en eje menor. Adenopatía paracardíaca, retrocrurales. No se identifican lesiones óseas.
IMPRESIÓN: Hallazgos compatibles con tromboembolismo pulmonar sin signos de sobrecarga derecha. Signos de linfangitis carcinomatosa en el lóbulo inferior izquierdo. Extensas adenopatías de aspecto metastásico en el mediastino, cervicales inferiores e hiliares izquierdas. Leve derrame pleural bilateral. Leve derrame pericárdico.